Informe de TC de tórax

Hallazgos:
Se obtuvo una adecuada representación del tronco de la arteria pulmonar, el cual tiene un diámetro de 4 cm. No se observa defectos de llene hasta el nivel subsegmentario. En el parénquima pulmonar se advierte aumento difuso de la densidad en “vidrio esmerilado” asociado a engrosamiento septal y del intersticio peribroncovascular sugerentes de edema. Bandas de aspecto atelectásico bibasales, mayor a izquierda. No observo masas pulmonares. Árbol traqueo bronquial principal permeable. Aorta torácica de calibre normal, con calcificaciones a nivel del cayado y en la aorta descendente. Corazón globalmente aumentado de tamaño, llama la atención dilatación del ventrículo y la aurícula derechos, asociado a incurvación paradojal del septo intraventricular, extensas calcificaciones del plano valvular y del anillo mitral y también en el plano valvular aórtico. Calcificaciones de las paredes de las arterias coronarias. No observo derrame pericárdico. No observo derrame pleural. Hay reflujo de contraste a la vena cava inferior y las venas hepáticas. En los cortes que incluyen abdomen, llama la atención disminución del tamaño renal y presencia de leve ascitis perihepática y periesplénica.

Impresión:
Sin evidencias de tromboembolismo pulmonar actual. Los hallazgos descritos a nivel del parénquima pulmonar sugieren la presencia de edema intersticial. Calcificaciones de los planos valvulares mitral y aórticos sugerentes de valvulopatía, asociado a signos de ateromatosis aórtica y de las arterias coronarias. Signos tomográficos de hipertensión pulmonar y sobrecarga del ventrículo derecho.